Tomografía computada de tórax
Descripción de hallazgos: Vía aérea principal permeable. No se observan focos de condensación. Nódulo de 3 mm paracisural en el segmento superior de lóbulo inferior derecho. Nódulo de 5 mm en el segmento basal anterior del lóbulo inferior derecho (imagen 113). Nódulo de 4 mm en el segmento lingular inferior (imagen 94). Nódulo calcificado de 4 mm en el lóbulo superior izquierdo, benigno. Opacidad alargada focal lingular inferior, de aspecto atelectásico. No se observa derrame pleural. Grandes vasos mediastínicos de tamaño conservado. Corazón de tamaño normal. Calcificaciones en arterias coronarias y plano valvular aórtico. Linfonodos mediastínicos de tamaño normal. Pequeña hernia hiatal por deslizamiento. Tiroides aumentada de tamaño, nodular. Fracturas costales derechas de aspecto antiguo.
Impresión: Nódulos pulmonares bilaterales, de naturaleza indeterminada. Ateromatosis coronaria. Bocio nodular.